INFORME DE TC DE TÓRAX

DESCRIPCIÓN DE HALLAZGOS:
Vía aérea principal permeable. Engrosamiento bronquial leve en segmentos basales del lóbulo inferior derecho.. Se ha retirado la sonda enteral. Menor tamaño del foco de condensación hipodenso del lóbulo inferior derecho, con pequeñas burbujas en su interior, que también han disminuido forma significativa. Persistencia de la lesión cavitada basal medial adyacente, con mínimo contenido líquido en su interior y que ha disminuido de tamaño respecto a estudio previo. Discreto realce de las hojas pleurales. También han disminuido de forma significativa los focos periféricos de condensación y en vidrio esmerilado de los lóbulos superiores. Las imágenes de relleno alveolar del lóbulo inferior izquierdo, prácticamente se han resuelto. No han aparecido nuevos focos de condensación. Bandas parenquimatosas bilaterales, mayores en campo pulmonar derecho. Se ha resuelto del neumotórax derecho, así como también se observa disminución del derrame pleural, siendo actualmente laminar, persistiendo algunos pequeños lóculos de derrame. Corazón de tamaño normal. Pericardio sin derrame. Persisten las adenopatías, sin cambios significativos. No se observa lesiones óseas traumáticas ni destructivas. Resto del estudio sin cambios.

IMPRESIÓN:
Disminución y resolución significativa de focos de condensación multifocales. La imagen sugerente abscedación del lóbulo inferior derecho también muestra menor tamaño. Disminución del derrame pleural derecho, persistiendo algunos pequeños lóculos, con uno de mayor tamaño en situación basal medía derecha.